Hallazgos:
Vía aérea principal permeable. No se observa imágenes de condensación. Opacidades parenquimatosas densas irregulares, asociadas a fenómenos de retracción en los vértices de los lóbulos superiores y en el lóbulo medio, asociado a signos de disminución de volumen, sin cambios. Tenues opacidades en vidrio esmerilado en la periferia de los lóbulos inferiores, inespecíficas. Pequeño nódulo pulmonar de 2 mm en el lóbulo superior derecho, sin cambios. No se observa derrame pleural ni neumotórax. Grandes vasos mediastínicos de calibre normal, con algunas placas de ateroma parcialmente calcificadas aórticas, en troncos supraaórticos. Linfonodos mediastínicos de hasta 10 mm. Fractura mínimamente desplazada del 6° arco costal derecho y arco anterior de la 6° izquierda. Reservorio de quimioterapia, con catéter con extremo en tronco venoso braquiocefálico izquierdo. Corazón de tamaño normal. Calcificaciones en arterias coronarias.

Impresión diagnóstica:
Cambios pulmonares de lóbulos superiores y lóbulo medio de aspecto post actínico. Ateromatosis cálcica aórtica de arterias coronarias. Fractura costales.